Informe de TC de tórax
Descripción de hallazgos: Tráquea y bronquios fuentes permeables. Grandes vasos mediastínicos de calibre y trayecto conservado. Derrame pleural derecho masivo, con colapso casi completo del pulmón derecho . No se observa engrosamiento pleural, lo que puede sugerir un transudado, sin embargo no adopta una situación gravitatoria dependiente en todos los cortes. Leve desviación del mediastino a izquierda. No se observan evidentes masa o un proceso infiltrativo en el parénquima. Nódulo de 3 mm a derecha. Nódulo de 8 mm en el segmento apicoposterior del LSI y dos de 5 mm adyacente a la cisura en la región inferior izquierda. Corazón de tamaño conservado. Leve derrame pericárdico No observo linfonodos mayores de 10 mm.
Impresión: Derrame pleural derecho masivo. Pequeños nódulos pulmonares de naturaleza indeterminado.